Descripción de hallazgos: Árbol traqueo bronquial principal permeable. No se observan focos de condensación. Nódulo de 4 mm en segmento basal posterior del lóbulo inferior derecho (imagen 171/284). Nódulo subpleural de 6 mm en el segmento apical del LID (imagen 143/284). No se observa derrame pleural ni pericárdico. Corazón de tamaño normal. Grandes vasos mediastínicos de calibre y trayecto conservados. No se identifican linfonodos mediastínicos aumentados de tamaño Tejido tímico en mediastino anterior normal. Esqueleto torácico sin lesiones infiltrativas ni traumáticas evidentes.
Impresión: Nódulos pulmonares de naturaleza indeterminada. Hiperplasia tímica.